Tomografía computada de tórax
Hallazgos: Tráquea y bronquios principales permeables. Tenues opacidades en vidrio esmerilado en la língula. Finas atelectasias subsegmentarias bilaterales. Nódulo de 3 mm en língula (Imagen 197). Algunos nódulos pulmonares calcificados menores a 5 mm, bilaterales. Leve derrame pleural izquierdo. No se observa derrame pleural izquierdo ni derrame pericárdico. Corazón de tamaño normal. Grandes vasos mediastínicos de calibre y trayecto normales. Persistencia de la vena cava superior izquierda, sin tronco venoso, la que drena al seno coronario. Linfonodos mediastínicos e hiliares. No se observa lesiones óseas destructivas.
Impresión diagnóstica: Pequeño nódulo en língula, de naturaleza indeterminada. Tenues focos de aspecto inflamatorio en la língula. Leve derrame pleural izquierdo.